TC de tórax

Descripción de hallazgos:
Árbol traqueo-bronquial principal permeable con leve engrosamiento bronquial. Opacidad en pared lateral de la tráquea compatible con secreción mucosa. Opacidad nodular con imágenes cistoideas en segmento apical del LSD (imagen 46) de 13 mm sin cambios. Nódulo subsólido en vidrio esmerilado de 5 mm (imagen 82) en el segmento lingular inferior sin cambios. Nódulo de segmento lateral basal LID no visible. No se observan nuevos nódulos mayores de 4 mm. Atelectasia del lóbulo medio de menor que en examen previo, actualmente compromete en mayor proporción el segmento medial. Atelectasias subsegmentarias en língula y base izquierda. Enfisema centrolobulillar de predominio en lóbulos superiores. Superficies pleurales y pericardio sin alteraciones. Corazón de tamaño normal. Grandes vasos mediastínicos de trayecto y calibre normales. Calcificaciones parietales en vasos supra-aórticos, arco aórtico y segmento descendente. Ganglios para-traqueales inferiores derechos calcificados. Adenopatía hiliar izquierda sin cambios. No se observan nuevas adenopatías. Bocio tiroideo Esqueleto torácico con cambios degenerativos. Sin lesiones traumáticas ni infiltrativas evidentes.

Impresión:
Nódulos del segmento apical LSD y segmento lingular inferior sin cambios. Atelectasia de LM de menor extensión Enfisema moderado Ateromatosis aórtica Se sugiere controlar en plazo no mayor de 1 año.